Hallazgos:
Tráquea y bronquios principales permeables. Leve neumotórax derecho. Tubo de drenaje pleural ingresando por el hemitórax derecho, de trayecto anterior con su extremo distal ubicado en relación a línea mediastínica anterior. No se evidencia compromiso atelectásico. No se observan imágenes de condensación ni derrame pleural. Pequeñas imágenes radiolúcidas apicales no mayores de 3 mm sugerentes de blebs. Corazón de tamaño normal. Grandes vasos mediastínicos de calibre y trayecto conservado. No se identifican linfonodos mediastínicos ni hiliares aumentados de tamaño. Esqueleto óseo torácico sin alteraciones significativas. Leve enfisema de las partes blandas de la pared torácica.

Impresión:
Pequeñas imágenes radiolúcidas apicales que pueden corresponder a blebs. Neumotórax derecho en tratamiento. Leve enfisema subcutáneo derecho.